Hallazgos:
Árbol traqueo-bronquial principal permeable. Menor permeabilidad de los bronquios segmentarios posteriores de lóbulos inferiores. Tubo endobronquial con extremo monobronquial derecho. Pulmones poco insuflados, con imágenes de condensación en los aspectos dependientes de ambos campos pulmonares, asociados a algunas opacidades en vidrio esmerilado mal definidas. Tubo pleural derecho. Minimo neumotorax residual ipsilateral. No se observa derrame pleural ni pericárdico. Corazón de tamaño normal. Grandes vasos mediastínicos de trayecto y calibre normales. No se observan linfonodos mediastínicos aumentados de tamaño. Fractura no desplazada del aspecto media de la escápula derecha. Fractura de el proceso transverso derecho de T4 Fractura de la tercera costilla derecha y octava costilla izquierda cercana a la articulación costovertebral . Fractura cuerpo vertebral de T3.

Impresión:
Algunos focos de contusión hemorrágica pulmonares bilaterales, asociados a condensación atelectásica de los aspectos dependientes de ambos campos pulmonares. Fractura no desplazada a nivel de la escápula derecha. Fractura en la edema del cuerpo vertebral de T3, del proceso transverso derecho de T4, en 3ª costilla derecha y 8ª costilla izquierda. Tubo endobronquial con extremo distal en bronquio derecho.